TC de tórax

Hallazgos:
Adquisición en espiración. Árbol traqueo-bronquial principal permeable. No se observan focos de condensación ni nódulos pulmonares de carácter sospechoso. Moderado derrame pleural derecho y leve derrame pleural izquierdo, con atelectasias pasivas en ambos lóbulos inferiores. No se observa neumotórax. Superficie pericárdica sin alteraciones. Corazón de tamaño aumentado. El tronco la arteria pulmonar mide 28 mm. Grandes vasos mediastínicos de calibre conservados, con placas ateroma calcificadas en el arco aórtico, aorta descendente y en origen de los vasos supraaórticos. Arteria subclavia derecha aberrante y origen común de ambas carótidas comunes, como variante anatómica. No se observan linfonodos mediastínicos aumentados de tamaño. Esqueleto torácico sin lesiones traumáticas ni infiltrativas evidentes. Nódulos tiroideos hipodensos de hasta 7 mm en ambos lóbulos.

Impresión:
Derrame pleural bilateral, moderada a derecha hiliar izquierda. Cardiomegalia global. Nódulos tiroideos bilaterales. Ateromatosis aórtica.